TC de tórax
Hallazgos: Tubo traqueal bien posicionado. Tubo de drenaje pleural derecho con extremo distal en segmentos basales posteriores del lóbulo inferior derecho, sin cambios de posición. No se observan imágenes de condensación. Derrame pleural bilateral laminar a derecha y leve a izquierda probablemente tabicado, con atelectasia de los segmentos basales posterior y lateral del lóbulo inferior izquierdo. Se ha resuelto el neumotórax derecho presente estudio previo. Leve engrosamiento pericárdico asociado a leve derrame. Corazón de tamaño normal. Grandes vasos mediastínicos de trayecto y calibre conservado. Calcificaciones parietales del arco aórtico. Dos catéteres venosos central izquierdo con extremo distal en vena cava superior. Dudoso defecto de llene de arterias segmentarias del lóbulo inferior izquierdo, que se sugiere estudiar dirigidamente según sospecha clínica. No se observan adenopatías mediastínicas. Colección paraesofágica inferior derecha de similar tamaño que en estudio previo. Disminución leve del enfisema de partes blandas toracoabdominal derecho. Sonda de alimentación enteral en el esófago con extremo distal en el estómago. Esqueleto torácico sin lesiones traumáticas ni infiltrativas evidentes.